Informe de TC de tórax

Hallazgos:
Vía aérea principal permeable. Pequeñas bronquiectasias en el lóbulo inferior derecho. No se observa imágenes de condensación. Atelectasias subsegmentarias en lóbulo medio, língula y lóbulos inferiores. Algunos nódulos pulmonares bilaterales, el mayor de 7 mm en el segmento basal posterior del lóbulo inferior izquierdo. Tenues densidades micronodulares en los lóbulos superiores, posiblemente en relación a hábito tabáquico. No se observa derrame pleural ni neumotórax. Grandes vasos mediastínicos de trayecto y calibre conservados, con algunas placas de ateromas parietales aórticas. Corazón de tamaño normal. Linfonodos mediastínicos hiliares de tamaño normal. Algunos linfonodos paraaórticos derechos de hasta 5 mm.

Impresión diagnóstica:
Nódulos pulmonares bilaterales de naturaleza indeterminada. Pequeñas bronquiectasias del lóbulo inferior derecho. Ateromatosis cálcica aórtica. Linfonodos paraaórticos derechos levemente aumentados de tamaño.